Hallazgos:
Traquea y bronquios principales permeables. Campos pulmonares bien expandidos . No hay condensaciones. No hay signos de enfermedad de vía aérea pequeña. No se observa derrame pleural. Corazón de tamaño normal. No hay derrame pericardio . Fractura de la apófisis transversa derecha de la vértebra dorsal numero 1 .

Impresión:
Fractura de la apófisis transversa derecha de la primera vertebra dorsal.